Hallazgos:
Árbol traqueobronquial principal permeable. Engrosamiento septal liso interlobulillar en el pulmón derecho, de predominio basal, sin cambios. No han aparecido focos de condensación. Bandas atelectásicas basales del lóbulo inferior derecho. Ha disminuido de derrame pleural derecho, actualmente laminar, con bolsillos que no superan los 10 mm de espesor. Se ha instalado tubo pleural derecho ingresando por 8vo espacio intercostal lateral, con trayecto infradiafragmático aparentemente planes peritoneal, para luego dirigirse hacia superior, con extremo distal en el espacio pleural de la región apical ipsilateral. Otro tubo pleural ingresando por el quinto espacio intercostal derecho con extremo distal en receso costofrénico posterior derecho. Ha aparecido neumotórax derecho leve. Persiste derrame pericárdico leve, de leve mayor cuantía. Leve cantidad de líquido y burbujas de gas en el mediastino anterior paracardíaco derecho, no ha variado de forma significativa. No se observa colecciones mediastínicas delimitadas. Tubos de drenaje mediastínico sin cambios en su posición. Persisten adenopatías hiliares derechas. Ha aumentado el enfisema de partes blandas en el hemitórax derecho. Aumento de volumen y densidad de las partes blandas cervicales inferiores, con leve cantidad líquido, sin colecciones definidas, con un fino drenaje en su espesor, también sin cambios. Catéter venoso central derecho con extremo distal en vena cava superior. En la porción visible de abdomen se observa moderado neumoperitoneo.

Impresión diagnóstica:
Aparición de neumoperitoneo y neumotórax derecho, posiblemente secundarios a los tubos de drenaje. Disminución en cuantía del derrame pleural derecho. Aumento del enfisema de partes blandas del hemitórax derecho. El resto del estudio no presenta cambios significativos.